Hallazgos:
Árbol tráqueo-bronquial principal permeable. Pulmones bien insuflados, sin imágenes de fibrosis. Bandas atelectásicas en lóbulo medio y base izquierda. No se observa nodulos pulmonares sospechosos. No se observa derrame pleural. Grandes vasos mediastínicos de trayecto y calibre normal. No se observa linfonodos mediastínicos aumentados de tamaño. Corazón de tamaño normal. Válvula mitral protésica. Alambres de cerclaje esternal indemnes.

Impresión:
Sin evidencias de fibrosis pulmonar. Bandas atelectásicas bilaterales.